HALLAZGOS:
Árbol traqueo-bronquial principal permeable. El nódulo espiculado en segmento anterior LSI es de mayor tamaño, actualmente mide 23 x 26 mm. La masa del segmento anterior de LSD, también es de mayor tamaño, actualmente mide 51 x 26 mm. Componente atelectásico adyacente a las lesiones, sin cambios. Mayor tamaño del nódulo sólido del LM (imagen 59), mide 10 mm. Ha parecido un nódulo sólido de 5 m en el segmento apical del LSD (imagen 33). Engrosamiento nodular cisural a derecha. Ha aparecido derrame pleural de leve cuantía a derecha. Corazón y pericardio sin alteraciones. Grandes vasos mediastínicos de trayecto y calibre normal, sin cambios. Linfonodo paraaortico e hiliar derecho, sin variaciones. Alteraciones escleróticas de cuerpos vertebrales sin cambios. Nódulos tiroideos sin variaciones.

IMPRESIÓN:
Mayor tamaño de la masa y nódulo de ambos lóbulos superiores, así como también del nódulo en el LM, previamente descritos. Engrosamiento nodular pleural derech, de reciente aparición. Leve derrame pleural derecho. Resto sin cambios.